INFORME DE TC DE TÓRAX

DESCRIPCIÓN DE HALLAZGOS:
Tronco de la arteria pulmonar de calibre normal. Las imágenes de trombo visibles en tomografía computada previa han desaparecido. Persiste el foco de condensación periférico en el segmento basal posterior del lóbulo inferior izquierdo. Ha experimentado discreto crecimiento en su polo inferior. Provoca discreta retracción del tejido extra pleural. No se observa linfonodos mediastínicos aumentados de tamaño. En hilio izquierdo se identifica un linfonodo de aproximadamente 11 x 6 mm de diámetro. Adyacente a la región póstero medial del bronquio del lóbulo inferior izquierdo se identifica otro linfonodo de 11 x 8 x mm de diámetro., y otros en la zona del ligamento pulmonar inferior de aproximadamente 10 x 8 x mm.